TC de tórax

Descripción de hallazgos:
Árbol traqueo-bronquial principal permeable. Marcada disminución de tamaño (de 13 a 7 mm.) y densidad del nódulo perivascular del segmento superior del lóbulo inferior derecho y del acúmulo de micronódulos y vidrio esmerilado adyacentes. Disminución de tamaño de los infonodos hiliares e interlobares derechos, actualmente miden hasta 7 mm. No se observan linfonodos mediastínicos aumentados de tamaño. Superficies pleurales y pericardio sin alteraciones. Corazón de tamaño normal. Grandes vasos mediastínicos de trayecto y calibre normales. Esqueleto torácico sin lesiones traumáticas ni infiltrativas evidentes.

Impresión:
Disminución de tamaño de nódulo pulmonar derecho y las adenopatías asociadas, lo que sugiere etiología inflamatoria - Infecciosa.